TC DE TÓRAX
HALLAZGOS: Examen técnicamente adecuado, con buena opacificación de la arteria pulmonar y sus ramas. Defectos de llenado centrales suboclusivos en ramas subsegmentarias anteriores del LSD. Tronco de la arteria pulmonar mide 21 mm. Cámaras cardíacas de tamaño normal, con relación VD/VI conservada. Pericardio fino. Grandes vasos mediastínicos de trayecto y calibre normal. Catéter subclavio derecho con extremo distal en AD. Neumotórax laminar derecho. Tubo pleural con extremo distal en tercio medio contactando la unión pleural anterior. Vía aérea central permeable. Tubo traqueal con extremo distal a 39 mm de la carina. Extenso vidrio esmerilado difuso, que solo respeta algunos lobulillos superiores y otros aislados en otros segmentos, asociado a condensaciones periféricas en lóbulos inferiores, algunas de ellas con morfología en atolón. Compromete aproximadamente el 80-90% del parénquima pulmonar. Adenopatías subaórticas de hasta 11 mm e hiliares de hasta 9 mm. Sonda enteral con extremo distal infradiafragmático. Leve enfisema de partes blandas de la pared torácica adyacente a sitio de entrada del tubo de drenaje. No se observa lesiones óseas de aspecto agresivo.
IMPRESIÓN: Tromboembolismo pulmonar subsegmentario anterior del lóbulo superior derecho, de aspecto agudo y sin signos de sobrecarga derecha. Neumotórax laminar derecho. Hallazgos pulmonares sugerentes de neumonía por COVID-19. Adenopatías mediastínicas e hiliares de aspecto reactivo.